Descripción de hallazgos:
Adecuada opacificación de la arteria pulmonar y sus ramas. No se observan defectos de llene en el árbol arterial pulmonar. El tronco de la arteria pulmonar mide 30 mm de diámetro. Relación VD/VI < 1. Persiste discreta dilatacion de la aorta ascedente, mide 42 mm. La descendente presenta un calibre conservado. Pequeñas calcificaciones aórticas parietales. Persiste prominencia de la vena ácigos y hemiácigos secundaria a obstrucción de la vena cava inferior, sin cambios significativos respecto al estudio previo. No se observan adenopatias mediastinicas. Corazón de tamaño normal. Superficies pleurales y pericardio sin alteraciones. Arbol traqueobronquial principal permeable. Nodulo de 4 mm calcificado en el segemtno basal medial del LII, sin cambios. Bandas atelectasicas subsegmentarias basales derechas. Persiste hernia diafragmatica posterior derecha, sin cambios respecto a exámenes previos. Nódulo tiroideo izquierdo de 20 mm, sin cambios. Esqueleto torácico sin alteraciones.

Impresión diagnóstica:
Examen sin signos de tromboembolismo pulmonar. Dilatación ectasica de la aorta ascendente. Resto del estudio sin cambios significativos respecto a examen de Abril 2014.